INFORME DE TC DE TÓRAX
DESCRIPCIÓN DE HALLAZGOS: Se logra regular contraste a nivel de arteria pulmonar y ramas segmentarias. En estas condiciones no se observan defectos de llene sugerentes de trombos hasta ramas segmentarias. Arteria pulmonar a nivel de la bifurcación de calibre normal. Cardiomegalia global. Árbol tráqueo-bronquial principal permeable. Foco de relleno alveolar en segmentos basales de LII. No se observa derrame pleural. Multiples adenopatías mediastínicas, la mayor en ubicación paratraqueal superior derecha, de 18 mm. Grandes vasos mediastínicos de trayecto y calibre normal. A nivel del tercio distal de aorta descendente se observa una masa mal delimitada que la rodea sin comprometer su lumen, asociado a otras imágenes nodulares mal definidas paraaórticas. Incidentalmente se observan múltiples lesiones focales esplénicas hipovasculares y colelitiasis. Se visualiza parcialmente una imagen bien delimitada adyacente al riñón derecho de 12,5 cm diámetro mayor, con áreas de mayor densidad que se sugiere estudiar dirigidamente con TC de abdomen y pelvis con contraste.
IMPRESIÓN DIAGNÓSTICA: Examen técnicamente limitado, en estas condiciones sin evidencia de tromboembolismo pulmonar hasta ramas segmentarias. Cardiomegalia global. Foco de relleno alveolar en LII, compatible con cuadro infeccioso. Múltiples adenopatías mediastínicas y masa periaórtica que también puede corresponder a conglomerado de adenopatías. Múltiples lesiones focales esplénicas hipovasculares, dentro del diagnóstico diferencial considerar etiología infecciosa incluyendo TBC , otra posibilidad es compromiso secundario a sindrome linfoproliferativo. Colelitiasis